Informe de TC de tórax
Descripción de hallazgos: Tráquea y bronquios principales permeables. No se identifican imágenes de condensación. Tenues opacidades nodulares centrolobulillares en segmento basal posterior del lóbulo inferior derecho. Derrame pleural bilateral leve de densidad líquida con atelectasias subsegmentarias en segmentos basales de ambos lóbulos inferiores. En parénquima pulmonar extendido se identifican dos pequeños nódulos sólidos menores de 3 mm en lóbulo superior derecho (imágenes 127 y 129). Granuloma calcificado en lóbulo inferior derecho, benigno. Tronco la arteria pulmonar de calibre normal, mide 27 mm. Aorta torácica descendente, tortuosa y con mínima dilatación, mide hasta 30 mm. Placas ateromatosas calcificadas en aorta y arteria subclavia derecha. Vía venosa yugular derecha con extremo distal en vena cava superior. Corazón de tamaño normal. Calcificaciones coronarias. Pericardio sin derrame significativo. No se identifican adenopatías mediastínicas. Esqueleto torácico sin lesiones agresivas evidentes.
Impresión diagnóstica: Pequeños nódulos pulmonares, indeterminados. Derrame pleural con atelectasia subsegmentaria de ambos lóbulos inferiores. Ateromatosis aortocoronaria y de vasos supraaórticos.